TC de tórax

Hallazgos:
Árbol traqueo bronquial principal permeable. No se observan focos de condensación. Imagen nodular de 4 mm en relación a cisura menor. No se identifica derrame pleural. Pequeño engrosamiento subpleural basal derecho no específico. Corazón de tamaño normal. Grandes vasos mediastínicos de tamaño y calibre normales. Aorta ascendente mide 26 mm, aorta descendente 22 y tronco de la arteria pulmonar 21 mm. Ateromatosis aórtica . No se observa linfonodos mediastínicos aumentados de tamaño. Esqueleto toráxico sin lesiones. Falta reconstrucción sagital.

Impresión:
Pequeño engrosamiento en relación a cisura menor y subpleural posterior derecho, inespecíficos. Ateromatosis aórtica